Hallazgos:
Vía aérea principal permeable. Leve engrosamiento difuso de las paredes bronquiales. No se observa focos de condensación ni nódulos pulmonares de carácter sospechoso. Tenues focos de vidrio esmerilado en los segmentos lateral del lóbulo medio y basal posterior del lóbulo inferior izquierdo. Persiste sin cambios de tejido con densidad partes blandas retráctil del lóbulo superior derecho, con extensión mediastínica, descrito previamente. No se observa derrame pleural ni pericárdico. Grandes vasos mediastínicos permeables. Menor calibre de la rama de la arteria pulmonar del lóbulo superior derecho, conocido, sin variaciones. Corazón de tamaño normal. Disminución de tamaño de algunas adenopatías mediastínicas, a modo de ejemplo, una adenopatía retrotraqueal disminuyó de 11 a 6 mm. Sin lesiones óseas de carácter destructivo. Reservorio de quimioterapia pectoral izquierdo, con extremo de catéter en vena braquiocefálica derecha.

Impresión:
Tejido de partes blandas pulmonar y mediastínico superior derecho, sin cambios. Disminución de tamaño de las adenopatías mediastínicas. Tenues focos de vidrio esmerilado bilaterales, inespecíficos, pudieran ser de origen inflamatorio.